Informe de TC de tórax

Hallazgos:
Tráquea y bronquios principales izquierdos, del lóbulo superior y medio derechos permeables y de calibre normal. Engrosamiento bronquial del lóbulo inferior derecho. En el lóbulo inferior derecho se identifica una masa central, de bordes espiculados, con centro hipodenso, que contacta al diafragma y mide 38 mm en su diámetro mayor anteroposterior, produce obliteración del bronquio del segmento basal medial y se extiende en pequeña proporción al tejido adiposo mediastínico posterior derecho. La vena pulmonar inferior derecha se encuentra permeable, pero contactada por el tumor. Nódulo sólido en el segmento anterior del lóbulo superior derecho, que mide 4 mm (131) y otros de 3 mm en el segmento basal posterior del lóbulo inferior izquierdo (208 y 188) Varios nódulos subpleurales y pericisurales bilaterales de hasta 4 mm (a derecha:137, 162, 165, 190; a izquierda: 119, 172). Atelectásias subsegmentarisa basales en el lóbulo inferior derecho. No se observa derrame pleural, focos de condensación ni neumotórax. Adenopatías en hilio derecho, prevasculares izquierdos y axilar derecho de morfología redondeada y centro hipodenso, de hasta 9 mm. Corazón de tamaño normal. Sin derrame pericárdico. Calcificaciones en arterias coronarias. Grandes vasos mediastínicos de trayecto y calibre normal. Dilatación de las arterias bronquiales. Múltiples lesiones escleróticas en todos los cuerpos vertebrales visibles, el esternón, las clavículas, costillas y escápulas. Hemangioma en cuerpo vertebral de T10. Fractura de aspecto antiguo de la apófisis espinosa de C6 con leve angulación de los segmentos óseos.. Atrofia significativa de músculo pectoral mayor izquierdo. Pequeños nódulos hipodensos tiroideos bilaterales. Tejido con densidad de partes blandas de 8 mm de espesor paravertebral dorsal inferior izquierdo a nivel T10.. Nódulo vascularizado de 6 mm en el 5to espacio intercostal derecho nódulo de 9 mm en el plano dermo-epidérmico dorsal superior derecho.

Impresión:
Masa pulmonar del lóbulo inferior derecho de aspecto neoplásico asociada a adenopatías mediastínicas izquierdas, hiliares y axilares derechas y lesiones óseas de aspecto secundario. Nódulos pulmonares bilaterales, tejido paravertebral izquierdo y nódulos torácicos derechos de naturaleza indeterminada